TC de tórax
Descripción de hallazgos: Vía aérea principal permeable, de calibre normal. No se observa focos de condensación, tampoco signos de fibrosis pulmonar. Atelectasia lingular inferior. Tenues opacidades en vidrio esmerilado en el segmento lateral del lóbulo medio y basal posterior del lóbulo inferior izquierdo. No se observa nódulos de carácter sospechoso ni derrame pleural. Calcificaciones parietales en la aorta. El tronco arteria pulmonar mide 30 mm. Corazón de tamaño normal, calcificaciones en arterias coronarias. No se observa derrame pericárdico. Adenopatías paracardíacas derechas de hasta 7 mm. No se identifica lesiones óseas de carácter agresivo.
Impresión: Pequeños focos de vidrio esmerilado bibasales, inespecíficos, pudieran ser de origen inflamatorio. Ateromatosis aortocoronaria. Adenopatías paracardíacas derechas.